TC de tórax

Descripción de hallazgos:
Examen técnicamente adecuado, con buena calcificación de la arteria pulmonar y de sus ramas principales. No identifico defectos de llene sugerentes de tromboembolismo pulmonar de aspecto reciente. Tronco de la arteria pulmonar de calibre normal, mide 24 mm. Corazón de tamaño normal, sin signos de sobrecarga ventricular derecha. Pericardio fino, sin derrame. No se observa derrame pleural. Bandas parenquimatosas subpleurales en lóbulo superior izquierdo, con algunas tenues calcificaciones, que pudieran ser de origen cicatricial. No observo nódulos pulmonares de aspecto sospechoso. Tenues opacidades reticulares subpleurales bilaterales algo mayores en bases pulmonares y algunas bronquiolectasias más evidentes en lóbulo superior derecho y en base pulmonar izquierda. No se observa panalización. Aorta torácica de calibre normal, con escasas placas ateromatosas parcialmente calcificadas. Troncos supraaórticos elongados, también muestran leve ateromatosis. No aprecio linfonodos mediastínicos mayores de 10 mm. Linfonodos subcarinales e hiliares derechos parcialmente calcificados Esqueleto torácico sin lesiones agresivas evidentes. Cambios postquirúrgicos en las partes blandas de la pared torácica derecha entre el 5ª y 6º arco costal anterior, con fractura consolidada del 5º arco. Cambios degenerativos de la columna toracolumbar. Lesión hipodensa en la cúpula hepática de 16 mm, que puede corresponder a un quiste.

Impresión:
Estudio sin hallazgos de tromboembolismo pulmonar. Bandas parenquimatosas en lóbulo superior izquierdo, de aspecto cicatricial. Opacidades reticulares y bronquiolectasias, que pueden estar en contexto de enfermedad pulmonar intersticial de extensión limitada y sin caracteres de especificidad. Ateromatosis aórtica y de vasos supraaórticos. Cambios postquirúrgicos de la pared torácica derecha.